Hallazgos: Examen técnicamente limitado, con opacificación suficiente del tronco de la arteria pulmonar y sus ramas principales. En estas condiciones no se observa defectos de llenado en el árbol arterial. Tronco de la arteria pulmonar mide 29 mm. Leve dilatación biventricular, con relación VD/VI menor a 1. Pericardio fino. Vía aérea central principal permeable. Secreciones traqueales bajas y en bronquio fuente derecho. Tubo traqueal con extremo distal a 45 mm de la carina. Cambios postquirúrgicos de lobectomía inferior derecha. Ha aparecido leve derrame pleural bilateral, mayor a derecha. Atelectasias segmentarias y subsegmentarias basales del LII. Atelectasias subsegmentarias lingular y derechas. Grandes vasos mediastínicos de calibre y trayecto conservado. Como variante de la arteria vertebral izquierda nace desde el arco aórtico. Lesión nodular con centro hipodenso anterior a la arteria subclavia izquierda de 20 mm en eje corto, sin cambios. Catéter venoso yugular y subclavio derechos con extremos distales en aurícula derecha. Catéter epicutáneo derecho con extremo distal en unión cavo-atrial. Sonda enteral con extremo distal infradiafragmático. Porciones visibles de abdomen destaca leve neumoperitoneo, de menor cuantía. Resto sin cambios.
Impresión: Sin evidencia de tromboembolismo pulmonar en ramas evaluables. Leve derrame pleural bilateral. Atelectasia parcial del lóbulo inferior izquierdo. Dilatación biventricular, con relación entre ambos conservada. Adenopatía prevascular sin cambios.